DESCRIPCIÓN DE HALLAZGOS:
Examen técnicamente adecuado, con buena opacificación de la arteria pulmonar y sus ramas. No se observan defectos de llene en el árbol arterial pulmonar. Tronco de la arteria pulmonar de 30 mm de diámetro, normal. Cámaras cardiacas de tamaño conservado, con relación VD/VI < 1. Aorta de calibre normal, sin alteraciones. No se observa adenopatías mediastínicos ni hiliares. No se observa derrame pleural. Árbol traqueo-bronquial principal permeable. Leve engrosamiento bronquial. Atelectasias subsegmentarias bibasales y del LM. No se aprecia imágenes de condensación ni nódulos sospechosos. Esqueleto torácico sin lesiones traumáticas ni infiltrativas evidentes. Cambios postquirúrgicos de by-pass gástrico. Hernia de la LMSU con contenido adiposo y asas de colon transverso, sin signos de complicación.

IMPRESIÓN:
Examen sin evidencias de tromboembolismo pulmonar. Atelectasias subsegmentarias bibasales y del LM.